Hallazgos: Vía aérea central permeable. Atelectasia completa del lóbulo inferior derecho y prácticamente completa del lóbulo medio, de leve mayor extensión respecto a estudio previo. Persiste el moderado - extenso derrame pleural derecho, actualmente con un catéter multipropósito con extremo distal bien situado en receso costofrénico anterior. No se observa signos de loculación, engrosamiento ni realce de las hojas pleurales. Ha aparecido derrame pleural de escasa cuantía a izquierda. Sin cambios significativo el foco de condensación periférico del lóbulo inferior izquierdo asociado a vidrio esmerilado de predominio subpleural, con algunas imágenes quísticas en su espesor de hasta 5 mm. Cambios en la morfología del compromiso alveolar del lóbulo superior izquierdo, con nuevas áreas de vidrio esmerilado, una lesión quística polilobulada de 6 mm en el espesor de uno de sus focos (imagen 51) y pequeños focos de condensación periféricos. Pequeños nódulos centrolobulillares agrupados aislados en la periferia del segmento anterior del lóbulo superior derecho (imagen 90), sin cambios. Corazón de tamaño normal. Leve cantidad de líquido pericárdico. Grandes vasos mediastínicos de trayecto calibre normales. Placas de ateroma cálcicas en arco aórtico y origen de la arteria subclavia izquierda. Adenopatías hiliares y a izquierda de hasta 10 mm. No se observa adenopatías mediastínicas. Cambios degenerativos de la columna cervical media y baja. No se observa lesiones óseas destructivas.
Impresión diagnóstica: Focos de condensación en lóbulo superior e inferior izquierdos, con áreas de vidrio esmerilado de mayor extensión en lóbulo superior. Adenopatías hiliares izquierdas. Moderado a extenso derrame pleural derecho sin cambios y aparición de derrame leve a izquierda.